Informe de TC de tórax

Hallazgos:
Árbol tráqueo-bronquial principal permeable. Grandes vasos mediastínicos de trayecto y calibre normal. No se observa neumotorax ni neumomediastino. Nodulo calcificado y densidades lineales de aspecto cicatricial en el lobulo superior izquierdo. No se observa derrame pleural. No se observa linfonodos mediastínicos aumentados de tamaño. Corazón de tamaño normal. No se observa fractura.

Impresión:
Sin hallazgos patológicos significativos